HALLAZGOS: Tráquea y bronquios permeables, de calibre conservado. Parénquima pulmonar sin focos de condensación ni nódulos sospechosos. Atelectasia subsegmentaria en el lóbulo medio. Superficies pleurales normales, sin derrame. Grandes vasos del mediastino de trayecto y calibre conservado. Corazón de tamaño normal. Linfonodos mediastínicos aumentados de tamaño principalmente ubicados en la regiones paratraqueales, paraaórticas, subaórtica y y subcarinal, de hasta 16 mm de diámetro. Adenopatías hiliares bilaterales, simétricas. Adenopatías paracardíacas. No se observan adenopatías en la regiones cervicales o axilares. Hígado y bazo de tamaño normal. Adenopatías en el eje celíaco.
IMPRESIÓN: Adenopatías hiliares y mediastínicas, que plantean el diagnóstico diferencial entre una sarcoidosis y enfermedad linfoproliferativa.